Informe de TC de tórax
Hallazgos: Vía aérea principal permeable. Leve engrosamiento difuso de las paredes bronquiales. No han aparecido nódulos pulmonares, no se observan focos de condensación. Superficies pleurales y pericardio sin alteraciones. Corazón de tamaño normal, sin derrame pericárdico. Grandes vasos mediastínicos permeables y de calibre conservado. Ateromatosis aórtica y coronaria. Reservorio de quimioterapia en región pectoral superior derecha, con extremo de catéter en vena cava superior. No se observaron linfonodos hiliares ni mediastínicos aumentados de tamaño. Esófago - entero anastomosis, sin colecciones ni masas circundantes. No se observan lesiones óseas de aspecto agresivo. Cambios degenerativos de la columna dorsal.
Impresión: Sin evidencias de diseminación torácica. Ateromatosis aórtica y coronaria.